TC de tórax
Hallazgos: Artefacto por movimiento respiratorio, que disminuye la calidad de imagen. Vía aérea principal permeable. No se observa focos de condensación. Patrón de atenuación en mosaico pulmonar bilateral, sin categórico atrapamiento aéreo en adquisición en espiración. Leve engrosamiento septal liso pulmonar bilateral y del intersticio axial. No se observa nódulos pulmonares de morfología sospechosa ni signos de enfermedad intersticial fibrosante. Tampoco se identificó en derrame pleural. Grandes vasos mediastínicos con dilatación de la arteria pulmonar, mide 35 mm. Calcificaciones parietales aórticas y en troncos supraaórticos. Corazón con aumento de tamaño de las aurículas, no se observa derrame pericárdico. Calcificación del anillo mitral y arterias coronarias. No se identificaron linfonodos mayores de 10 mm. Sin lesiones óseas de carácter agresivo. Hígado con aumento de tamaño relativo del lóbulo izquierdo y lóbulo caudado, lo que puede traducir daño hepático crónico.
Impresión: Signos de edema pulmonar. Signos de hipertensión pulmonar. Ateromatosis aortocoronaria. Cardiomegalia.